HALLAZGOS: Dilatación aneurismática y disección de la aorta torácica conocida, con prótesis tubular valvulada y trombosis parcial endoluminal hasta el origen de los vasos supraaórticos. Flap de disección con origen aproximadamente a nivel de la emergencia del tronco braquiocefálico derecho. Extensión proximal del flap de disección hacia el tronco braquiocefálico derecho y la arteria subclavia izquierda, continuándose caudalmente hacia la aorta abdominal. Carótida común izquierda con origen del lumen verdadero. Calibre máximo de 54 mm a nivel de la aorta torácica ascendente. Imagen de morfología sacular adyacente al aspecto lateral izquierdo de la aorta ascendente y previo al origen de los vasos supraaórticos, con densidad de 37 UH y sin realce con el uso de contraste. No se identifican cambios inflamatorios de los tejidos periprotésicos. Tampoco se observa derrame pleural ni pericárdico. Numerosos puntos de la re-entrada entre el lumen falso y verdadero, contabilizándose al menos 8 en el segmento torácico. Árbol traqueobronquial permeable. Tronco de la arteria pulmonar de 21 mm. Corazón de aumentado de tamaño, con signos de hipertrofia ventricular izquierda. Calcificaciones en vasos coronarios. No se identifican linfonodos mediastínicos mayores 10 mm. Superficies pleurales sin alteraciones. Árbol traqueo-bronquial principal permeable. No se observan imágenes de condensación Numerosos nódulos pulmonares bilaterales de distribución aleatoria, algunos de bordes espiculados y con broncograma aéreo. El de mayor tamaño mide 16 mm y se localiza en el lóbulo superior derecho (imagen 114). Esqueleto torácico sin lesiones infiltrativas evidentes. Suturas metálicas de esternotomía en línea media.
IMPRESIÓN: Disección aótica Stanford A conocida, con tubo valvulado parcialmente trombosado. Imagen sacular adyacente a la aorta ascendente, que puede corresponder a cambios postquirúrgicos o a un pseudoaneurisma. Numerosos nódulos pulmonares bilaterales, compatibles con metástasis. Cardiomegalia y signos de hipertrofia ventricular izquierda. Ateromatosis coronaria.